TC de tórax

Hallazgos:
Árbol traqueo bronquial principal permeable. Pulmones insuflados. Atelectasia plana basal izquierda. No se identifica foco de condensación ni nódulos mayores a 5 mm. Bandas atelectásicas bibasales. Superficies pleurales sin alteraciones. Corazón de tamaño normal. Pericardio sin alteraciones. Grandes vasos mediastínicos de trayecto y calibre conservado. Placas de ateroma calcificadas en el arco aórtico y coronarias. No se identifican linfonodos mediastínicos aumentados de tamaño. Esqueleto torácico sin alteraciones.

Impresión:
Atelectasia plana basal izquierda. No se identifica masas o nódulos pulmonares sospechosos. Ateromatosis aortocoronaria.